Hallazgos: Examen técnicamente adecuado, con buena opacificación de la arteria pulmonar y sus ramas. No se observan defectos de llene endovasculares en el árbol arterial pulmonar ni en sus ramas segmentarias compatibles con trombos. Tronco de la arteria pulmonar de 34 mm de diámetro. Relación VD/VI < 1. Ambos valores en rango normal. Aorta elongada, con abundantes placas calcificadas en la pared aórtica y arterias coronarias. Discreta dilatación de la aorta ascendente y descendente, mide 40 mm y 30 mm respectivamente. Imagen quística paraesofágica izquierda a la altura de la pared posterior de la aurícula izquierda, de aproximadamente 7.9 x 7.5 x 4.5 cm. Árbol traqueo-bronquial principal permeable. Pulmones adecuadamente insuflados, con focos de condensación bibasales, de aspecto atelectásico. Leve a moderado derrame pleural bilateral. No se observan linfonodos mediastínicos aumentados de tamaño. Cámaras cardíacas aumentadas de tamaño. Leve derrame pericárdico. Calcificaciones en el anillo de la válvula mitral.
Impresión diagnóstica: Examen sin evidencias de tromboembolismo pulmonar. Leve a moderado derrame pleural bilateral. Focos de condensación bibasales de aspecto atelectásico. Cardiomegalia. Ateromatosis cálcica aórtica y coronaria. Formación quística paraesofágica izquierda, de mayor tamaño respecto a examen previo.